TC de tórax

Descripción de hallazgos:
Corazón aumentado de tamaño a expensas de cavidades izquierdas. Plastía mitral y prótesis aórtica -raíz aórtica, sin evidencia de colecciones adyacentes o fuga paravalvular. Aorta torácica de calibre y trayecto normal, el anillo valvular aórtico prótesico mide 28 x 28 mm, la porción sinusal 41 x 39 mm y la unión sino-tubular 33x 31 mm. El tronco de la arteria pulmonar mide 27 x 29 mm y la aorta ascendente 35 x 34 mm. Arco aórtico mide 24 x 26 mm de diámetro transverso y la aorta descendente 29 x 29 mm de diámetro. Origen convencional de los troncos supraaórticos, que no muestran alteración en su segmento evaluado. No se observa defectos de llene compatibles con trombos o disección. Ateromatosis calcificada aórtica, coronaria y de vasos supraaórticos. Tráquea y bronquios principales permeables. No se observa imágenes de condensación ni nódulos. Atelectasias subsegmentarias bibasales. Leve derrame pleural izquierdo. No se observa linfonodos mediastínicos mayores de 10 mm. Líquido laminar en el mediastino anterior, de aspecto postquirúrgico. No se observa colecciones delimitadas. No se observan lesiones óseas traumáticas ni destructivas. Nódulo tiroideo izquierdo sin cambios. Alambres de esternotomía continuos, sin fracturas. No se observa signos de osteólisis esternal.

Impresión:
Examen sin evidencia de complicación paravalvular aórtica o mitral. Leve derrame pleural izquierdo. Ateromatosis aórtica, coronaria y de vasos supraórticos.